INFORME DE TC DE TÓRAX

HALLAZGOS:
Árbol traqueo-bronquial principal permeable. Bandas parenquimatosas retráctiles asociadas a opacidades nodulares, pequeñas calcificaciones, bronquiectasias por tracción y disminución de volumen en el segmento apical del LSD y en menor medida del segmento anterior, que no han variado, posiblemente cicatriciales. Las opacidades nodulares peribronquiales periféricas del lóbulo inferior derecho se han resuelto. No han aparecido otros nódulos. No se observa focos de condensación ni de vidrio esmerilado. Calcificaciones periféricas en el segmento basal posterior de LID, benignas. No se observa derrame pleural. Corazón de tamaño normal. Pericardio fino. Grandes vasos mediastínicos de trayecto y calibre normales. Leve ateromatosis parcialmente calcificada de los troncos supraaórticos. Reservorio de quimioterapia sobre el musculo pectoral mayor derecho, con extremo distal de catéter en vena cava superior. No se observan linfonodos mediastínicos aumentados de tamaño. No se observa lesiones óseas traumaticas ni destructivas.

IMPRESIÓN:
Cambios posiblemente fibrocicatriciales del LSD. Resolución de los nódulos peribronquiales del lóbulo inferior derecho. Resto del estudio sin cambios.